Informe de TC de tórax
Hallazgos: Tráquea y bronquios principales permeables. No se observan nódulos pulmonares sospechosos. Pequeño quiste aéreo de pared fina subpleural en el lóbulo superior izquierdo, sin cambios. Estructuras vasculares mediastínicas de trayecto y calibre normales. Catéter de quimioterapia con su extremo distal en vena cava superior. No se observa linfonodos mediastínicos aumentados de tamaño. Cámaras cardíacas de tamaño normal. Pericardio fino. No se observa lesiones óseas.
Impresión: Sin hallazgos sugerentes de diseminación intratorácica de su enfermedad de base.